TOMOGRAFÍA COMPUTADA DE TÓRAX
HALLAZGOS: Examen técnicamente adecuado, con buena opacificación de la arteria pulmonar y sus ramas. Numerosos defectos de llene central en árbol de la arteria pulmonar que se extienden desde la bifurcación del tronco hacia ambas ramas principales, ramas lobares bilaterales y algunas ramas segmentarias bilaterales con mayor compromiso de las ramas para los segmentos basales izquierdos. Tronco de la arteria pulmonar de 30 mm de diámetro. Cámaras cardiacas de tamaño conservado, con relación VD/VI conservada. Leve reflujo del medio de contraste hacia venas hepáticas. Restantes grandes vasos mediastínicos de calibre conservado y permeables. Placas ateromatosas calcificadas en aorta y vasos supraaórticos. Calcificaciones en vasos coronarios. No se observan linfonodos mediastínicos aumentados de tamaño. Se ha instalado tubo de drenaje pleural con extremo distal en situación intercisural en el tercio medio del hemitórax derecho. Significativa disminución del neumotórax derecho, actualmente de aspecto laminar. Moderado enfisema de las partes blandas de la pared torácica y región axilar. Árbol traqueo-bronquial principal permeable.
IMPRESIÓN DIAGNÓSTICA: Tromboembolismo pulmonar central y de ramas principales y segmentarias bilaterales, de aspecto reciente. Leve dilatación del tronco de arteria pulmonar y reflujo venoso hacia las venas hepáticas, hallazgos que pueden traducir algún grado de sobrecarga ventricular derecha. Significativa disminución del neumotórax derecho, actualmente de leve cuantía. Ateromatosis aortocoronaria y de vasos supraaórticos.